Hallazgos: Árbol traqueo-bronquial principal permeable. Pulmones moderadamente insuflados, con zonas en vidrio esmerilado en los segmentos postero-basales de ambos campos pulmonares de aspecto hipoventilatorio. No se observan imágenes de condensación ni nódulos sospechosos mayores de 4 mm. Superficies pleurales y pericardio sin alteraciones. Corazón de tamaño aumentado Grandes vasos mediastínicos de trayecto y calibre normales. Con electrodo de sonda marcapaso en ventrículo derecho, cuyo cable se encuentra continuo. No se observan linfonodos mediastínicos aumentados de tamaño. Esqueleto torácico sin lesiones.
Impresión diagnóstica: Cardiomegalia, sin cambios. Ateromatosis aórtica.